INFORME DE TC DE TÓRAX

ANTECEDENTES:
Fiebre sin foco, post operada de histerectomía abdominal.

HALLAZGOS:
Vía aérea principal permeable. No se observa focos de condensación ni nódulos sospechosos. Opacidades en vidrio esmerilado subpleurales bilaterales de predominio basal. No se observa derrame pleural. Grandes vasos mediastínicos permeables y de calibre normal. Corazón de tamaño normal. No se observa derrame pericárdico. No se identifica adenopatías mediastínicas o hiliares. Pequeñas adenopatías cervicales inferiores y supraclaviculares izquierdas de hasta 15 mm. Enfisema de partes blandas toracoabdominal derecho. Esqueleto torácico sin lesiones destructivas.

IMPRESIÓN:
Tenue vidrio esmerilado bilateral subpleural, inespecífico, pudiera ser hipoventilatorio o corresponder a enfermedad pulmonar difusa inicial. Pequeñas adenopatías cervicales inferiores izquierdas.